Informe de TC de tórax
Antecedentes: Dolor torácico. Obs tromboembolismo pulmonar.
Hallazgos: En el territorio vascular pulmonar no se observan defectos de llene que sugieran trombos. El tronco de la arteria pulmonar de calibre conservado, mide 25 mm. No se observan signos sugerentes de sobrecarga de cavidades derechas. Aorta torácica de trayecto y calibre normal. Linfonodos hiliares y mediastínicos sin alteraciones. Tráquea y bronquios permeables. No se observan focos de condensación o nódulos sospechosos. Banda atelectásicas subsegmentarias posteriores bilaterales, escasas. Estructura ósea sin lesiones destructivas o infiltrativas.
Impresión diagnóstica: Examen sin hallazgos sugerentes de tromboembolismo pulmonar.